INFORME DE TC DE TÓRAX
DESCRIPCIÓN DE HALLAZGOS: Árbol traqueo bronquial principal permeable. Pulmones adecuadamente insuflados. No se observan focos de condensación. Se observa un nódulo pulmonar con calcificación gruesa en su espesor, de 9 mm, ubicado en segmento apico posterior de LS izquierdo. Nódulos no calcificados de 4 mm en segmento apical derecho, y de 3 mm basal posterior del LII. Superficies pleurales y pericardio sin alteraciones. Grandes vasos mediastínicos de trayecto y calibre normal. Corazón de tamaño normal. No se observan linfonodos mediastínicos aumentados de tamaño. Linfonodos mediastínicos calcificados, perihiliares izquierdos.
IMPRESIÓN DIAGNÓSTICA: Diminutos nódulos pulmonares de naturaleza indeterminada, considerar control con TC en 6 o 12 meses. Nódulo calcificado del LSI asociado a ganglios hiliares y mediastinicos calcificados, consistentes con TBC antigua.